Antecedentes: Obs nódulo pulmonar.
Hallazgos: Examen realizado en espiración y con artefactos de movimiento. Ascenso del hemidiafragma derecho. Atelectasia y condensación del lóbulo medio. Aumento atenuación en vidrio esmerilado y focos de relleno alveolar peribronquiales en el lóbulo inferior derecho. Foco de condensación basal posterior izquierdo. Derrame pleural marginal izquierdo. No se observan nódulos pulmonares sospechosos. Pequeñas opacidades nodulares en el lóbulo medio de 4 mm. Aorta torácica y arteria pulmonar de calibre conservado. Placas de calcio en la pared aórtica y arterias coronarias. Corazón de tamaño normal. No se observan adenopatías hiliares o mediastínicas. Linfonodos cervicales inferiores y axilares normales. Estructura ósea sin lesiones destructivas o infiltrativas. Fracturas costales antiguas.
Impresión: Focos de condensación bibasales. Derrame pleural izquierdo leve. Aterosclerosis aórtica y coronaria.